TOMOGRAFÍA COMPUTADA DE TÓRAX
DESCRIPCIÓN DE HALLAZGOS: Tráquea y bronquios principales permeables. Enfisema pulmonar de predominio centrolobulillar. No se observan nódulos ni focos de condensación o signos de neumopatía intersticial. Granuloma calcificado en el lóbulo superior derecho. Grandes vasos de configuración y calibre conservado. Ateromatosis aórtica y de arterias coronarias. Corazón de tamaño normal. Linfonodos hiliares y mediastínicos, de tamaño normal. Glándulas suprarrenales normales. Pequeña imagen cálcica de 6 mm en la vesícula compatible con un cálculo.
IMPRESIÓN DIAGNÓSTICA: Enfisema pulmonar. Ateromatosis aórtica y de arterias coronarias.